Hallazgos: Árbol traqueo-bronquial principal permeable. No se observa imágenes de condensación ni nódulos sospechosos. Prácticamente se ha resuelto la atelectasia del lóbulo medio, persistiendo sólo algunas bandas atelectásicas en la periferia, con mínimo vidrio esmerilado y leve dilatación bronquiolar. No se observa las bandas atelectásicas en la língula ni en los lóbulos inferiores descritas previamente. Superficies pleurales y pericardio sin alteraciones. Corazón de tamaño normal. Grandes vasos mediastínicos de calibre y trayecto conservados. No se observa linfonodos mediastínicos aumentados de tamaño. Esqueleto torácico sin lesiones traumáticas ni infiltrativas. Clips quirúrgicos sobreproyectados a la región mamaria derecha, adyacente a los cuales se observa un pequeño foco redondeado de aumento de la densidad del tejido adiposo, de 22 mm, que puede corresponder a necrosis grasa. Granuloma hepático calcificado. Clips quirúrgicos en lecho vesicular.
Impresión: Bandas atelectásicas en el lóbulo medio.